Informe de TC de tórax

Descripción de hallazgos:
Árbol traqueobronquial principal permeable. No se observa imágenes de condensación ni nódulos sospechosos. Pequeños nódulos bilaterales calcificados de hasta 5 mm, de aspecto benigno. Superficies pleurales y pericardio sin alteraciones. Corazón de tamaño normal. Calcificaciones coronarias. Grandes vasos mediastínicos de calibre y trayecto conservados. Ateromatosis calcificada aórtica y de vasos supraaórticos. No se identifican linfonodos mediastínicos mayores a 10 mm. No se observan lesiones óseas infiltrativas ni destructivas. Cambios degenerativos de la columna dorsal.

Impresión diagnóstica:
Control de cáncer de próstata sin signos de diseminación intratorácica. Ateromatosis calcificada aortocoronaria.